Informe de TC de tórax
Descripción de hallazgos: Tubo de traqueostomía bien posicionado, con el extremo distal a unos 4 cm de la carina. Ocupación por material hipodenso de parte del bronquio principal derecho y segmentarios basales de ese lado. Atelectasia pasiva de ambos lóbulos inferiores mayor a derecha, extensa consolidación con bronco grama aéreo del lóbulo superior derecho. Moderado enfisema pulmonar de predominio centro lobulillar derecho. Moderado enfisema pulmonar de predominio centro lobulillar y en lóbulos superiores asociado a cicatrices parenquimatosas de ambos vértices pulmonares. Derrame pleural derecho de moderada cuantía, con un gran componente hiperdenso hacia anterior, lo que indica la presencia de un hematoma, neumotórax derecho de leve cuantía. También hay pequeños focos de consolidación del campo pulmonar izquierdo. La aorta y la arteria pulmonar son de calibre normal. Corazón de tamaño normal. Derrame pericárdico de leve cuantía. Durante el examen no se advierte extravasación del medio de contraste, si bien existe escasa visualización de la arteria mamaria interna derecha, lo que puede reflejar una lesión vascular. Hematomas en la pared torácica derecha la cual presenta burbujas de gas y línea de sutura quirúrgica. Varios defectos costales derechos, posiblemente post quirúrgicos al igual que una esternotomía que incluye el manubrio y parte del cuerpo esternal. Tubo pleural dirigido hacia el vértice derecho.
Impresión diagnóstica: Hemotórax derecho, leve neumotórax ipsi lateral. Focos neumónicos que predominan en el lóbulo superior derecho. Enfisema pulmonar. Contenido hipodenso, sugerente de secreciones en el lúmen bronquial derecho. Derrame pleural izquierdo de leve cuantía. Mala visualización de la arteria mamaria interna derecha, sugerente de lesión vascular de esta.